Informe de TC de tórax

Hallazgos:
Árbol tráqueo-bronquial principal permeable. Grandes vasos mediastínicos de trayecto y calibre normal. Condensación basal derecha y condensación nodular de aproximadamente 11 mm en segmento basal medial derecho. Banda atelectasica basal izquierda. No se observa derrame pleural. No se observa linfonodos mediastínicos aumentados de tamaño. Granuloma calcificado en segmento superior del lóbulo inferior derecho de 3 mm de diámetro. Corazón de tamaño normal. Hepatoesplenomegalia. Vía venosa insinuada en aurícula derecha.

Impresión:
Condensación basal derecha asociada a condensación nodular basal medial ipsilateral. Banda atelectasica basal izquierda.